Hallazgos:
Árbol traqueo bronquial principal permeable. Se observa tubo endotraqueal a 25 mm de la carina. Han disminuidos focos de relleno alveolar bilaterales descritos en estudio previo, con mayor expansión de lóbulo inferior derecho, persistiendo una banda atelectásica a este nivel. Superficies pleurales y pericardio sin alteraciones. Corazón de tamaño normal. Grandes vasos mediastínicos de trayecto y calibre normales. Ateromatosis aórtica y coronaria. No se observan linfonodos mediastínicos aumentados de tamaño. Esqueleto torácico sin lesiones infiltrativas evidentes. Fracturas de aspecto antiguo en el sexto y séptimo arco costal derecho. Vía venosa central y catéter de hemodiálisis derechos sin variaciones. Sonda enteral con extremo distal infradiafragmático.

Impresión diagnóstica:
Disminución de los focos de relleno alveolar bilaterales. Banda atelectásica basal derecha. Ateromatosis aortocoronaria.